HALLAZGOS:
Adecuada opacificación de la arteria pulmonar hasta sus ramas secundarias. Imagen compatible con trombo a nivel de la rama para el lobulo medio, ambos lóbulos inferiores y ambos lobulos superiores El tronco de la arteria pulmonar se observa aumentado de calibre, mide 3,2 cms. La relación ventrículo izquierdo ventrículo derecho es menor a uno. Campos pulmonares moderadamente insuflados. Foco de condensación periférico a nivel del lobulo medio compatible con infarto pulmonar. Áreas parchadas de aumento de la densidad del parénquima pulmonar en vidrio esmerilado. Imágenes hipoventilatorias en ambas bases pulmonares. No se observa derrame pleural. Aumento de tamaño de cavidades cardiacas. No se observa derrame pericárdico. Calcificaciones a nivel de la válvula aórtica. Aorta torácica de calibre y trayecto conservados con ateromatosis difusa. No se observan adenopatías hiliares ni mediastínicas. Aumento de tamaño difuso de la glándula tiroides de aspecto nodular asociado a calcificaciones difusas.

IMPRESIÓN:
Tromboembolismo pulmonar según lo descrito, asociado a signos de hipertensión pulmonar. Aumento de tamaño de cavidades cardiacas. Ateromatosis aortica. Bócio difuso de aspecto nodular que se sugiere estudiar em forma dirigida